Hallazgos:
Vía aérea principal permeable. Mínima dilatación bronquial cilíndrica en lóbulo medio y lóbulo inferior izquierdo. Atelectasias en banda crónicas en el lóbulo medio y lóbulo inferior izquierdo. No se observa focos de condensación. Tampoco se identifica nódulos pulmonares de carácter sospechoso. Pequeño nódulo subpleural de 3 mm en el lóbulo superior derecho, sin cambios. Cisura accesoria en el lóbulo superior izquierdo. No se observa derrame pleural. Las placas pleurales derechas parcialmente calcificadas que se controlan no muestran variaciones de tamaño. Grandes vasos mediastínicos de calibre normal. Corazón de tamaño normal. No se observa derrame pericárdico. Muy pequeña hernia hiatal por deslizamiento. No se observaron adenopatías ni lesiones óseas de carácter agresivo.

Impresión diagnóstica:
Placas pleurales derechas sin cambios.